Informe de TC de tórax

Descripción de hallazgos:
Se obtuvo buena representación del tronco y las ramas de la arteria pulmonar. No se observan defectos de llenado sugerentes de trombos. Calibre del tronco de la arteria pulmonar normal ( 2,2 cm). La relación entre el diámetro del ventrículo derecho y el ventrículo izquierdo es menor a 1. No se observa derrame pericárdico. Focos de condensación múltiples bilaterales, con algunos nódulos centrolobulillares rodeados de halo de vidrio esmerilado, algunas de ellas con pequeñas imágenes centrales sugerentes de cavitación, además se observan imágenes de árbol en brote. Bronquiectasias en el lobulo inferior a izquierda. Algunos linfonodos mediastínicos aumentados en numero. El calibre de las arterias bronquiales se encuentra dentro de lo normal.

Impresión:
Examen negativo para TEP. Múltiples focos de condensación bilaterales. Dentro de los diagnósticos considerar neumonia multifocal o cáncer bronqueoloalveolar.